Hallazgos: Vía aérea principal permeable. Leve engrosamiento de las paredes bronquiales bilateral, especialmente en los lóbulos inferiores. Extenso foco de condensación que compromete fundamentalmente el segmento posterior del lóbulo superior derecho, asociado a signos de disminución de volumen. Pequeño foco de relleno alveolar periférico en el segmento basal posterior del lóbulo inferior derecho. Atelectasias subsegmentarias bibasales. No se observa nódulos sospechosos ni derrame pleural. Grandes vasos mediastínicos de trayecto y calibre conservados. Reservorio en pared torácica anterior izquierda con catéter con extremo en aurícula derecha. Corazón de tamaño normal. Linfonodos mediastínicos menores de 10 mm. Nódulo hipodenso tiroideo izquierdo de 10 mm. Imágenes hipodensas hepáticas, de aspecto quístico, la mayor de 31 mm en el segmento II. Quiste renal izquierdo. Filtro en vena cava inferior. Alteración difusa de la densidad del esqueleto torácico, con áreas osteolíticas, aplastamientos vertebrales múltiples y fractura del cuerpo del esternón. Cemento en cuerpos vertebrales dorsales medios.
Impresión: Focos de condensación pulmonares derechos compatibles con neumonía. Las alteraciones descritas en el esqueleto torácico impresionan en contexto de mieloma. Nódulo tiorideo izquierdo.